Tomografía computada de tórax
Descripción de hallazgos: Árbol tráquea-bronquial principal permeable. No observo focos de condensación. No se han agregado nódulos pulmonares de aspecto sospechoso. Superficie pleural y pericardio sin alteraciones. Corazón de tamaño normal. Grandes vasos mediastínicos de trayecto y calibre normal. Escasas placas ateromatosas hipodensas en aorta torácica. No observo linfonodos mediastínicos mayores a 10 mm. Esqueleto torácico sin lesiones traumáticas ni destructivas evidentes. Varices esofágicas. Calcificación en situación paravertebral derecha del cuerpo de T12., sin cambios.
Impresión diagnóstica: Estudio sin evidencia de diseminación torácica. Ateromatosis aórtica. Varices esofágicas.